Tomografía computada de tórax
Hallazgos: Pulmones adecuadamente insuflados. Árbol traqueo bronquial principal permeable. Bandas atelectásicas subsegmentarias bibasales asociado a derrame pleural laminar bilateral. No se observa focos de condensación ni nódulos pulmonares mayores a 4 mm. Superficie pericárdica sin alteraciones. Corazón de tamaño normal. Grandes vasos mediastínicos de calibre y trayecto conservado. No se observan linfonodos mediastínicos aumentados de tamaño. Esqueleto torácico sin lesiones infiltrativas ni traumáticas evidente. No se identifica neumotórax ni neumomediastino.
Impresión: Atelectasias subsegmentarias bibasales asociadas a derrame pleural laminar bilateral.